TOMOGRAFÍA COMPUTADA DE TÓRAX

DESCRIPCIÓN DE HALLAZGOS:
Árbol traqueo-bronquial principal permeable. Han aparecido extensos focos de vidrio esmerilado comprometiendo todo los lóbulos pulmonares, algunos con patrón en empedrado. Aumento del derrame pleural bilateral moderado a derecha y leve a izquierda. Persisten los signos de edema del intersticio axial y periférico. Aumento de tamaño global cardiaco. Stent coronario en arteria descendente anterior. No se identifica derrame pericárdico. Placas calcificadas en vasos coronarios. Grandes vasos mediastínicos de trayecto y calibre normales. Ateromatosis aórtica parcialmente calcificada. No se observan linfonodos mediastínicos aumentados de tamaño. Marcapasos en región pectoral izquierda con extremo distal de electrodos en aurícula y ventrículo derechos.

IMPRESIÓN:
Significativa progresión de los focos en vidrio esmerilado. Signos de edema del intersticio axial y periférico que pueden traducir edema cardiogénico asociado. Leve aumento del derrame pleural bilateral. Ateromatosis aortocoronaria.